TOMOGRAFÍA COMPUTADA DE TÓRAX

HALLAZGOS:
Vía aérea principal permeable, con algunas imágenes de secreciones en el lumen de la traquea. No se observan focos de condensación. Atelectasias subsegmentarias en lóbulo medio y lóbulos inferiores. Nódulo sólido de 5 mm en el segmento lateral del lóbulo medio, sin variaciones significativas de tamaño. No se observa derrame pleural ni neumotórax. Aorta torácica permeable y de calibre conservado, con placas de ateroma parietales aórticas parcialmente calcificada. Tronco de la arteria pulmonar mide 33 mm. Corazón aumentado de tamaño. Leve cantidad de líquido pericárdico. No se observan linfonodos mediastínicos aumentados de tamaño. Pequeña hernia hiatal por deslizamiento. Imagen focal hepática parcialmente calcificada de aproximadamente 7 cm. Alteración difusa del esqueleto torácico con múltiples fracturas vertebrales y costales. Imagen lítica asociada a masa de partes blandas en relación a noveno arco costal posterior derecho, de significativo menor tamaño que en examen previo, actualmente mide aproximadamente 47 x 18 mm. Otra lesión de similares características que comprometía el cuerpo vertebral T5 prácticamente ha desaparecido, persistiendo la osteolisis de los elementos posteriores. El nódulo sólido paravertebral derecho a la altura de T10 actualmente mide 11 mm de eje mayor (previamente medía 19 mm).

IMPRESIÓN:
Nódulo pulmonar del lóbulo medio de naturaleza indeterminada, estable en tamaño. Alteración difusa del esqueleto torácico, compatible con mieloma múltiple. Lesiones líticas asociado a masa de partes blandas compatible con plasmocitomas de significativo menor tamaño que en examen previo. Cardiomegalia. Leve aumento de calibre de la arteria pulmonar.